TC de tórax

Descripción de hallazgos:
El nódulo pulmonar izquierdo ha disminuido de tamaño, medía 2.5 cm y actualmente mide 1.3 cm. También han disminuido de tamaño y número los nódulos metastáticos bilaterales y gran parte de ellos en las regiones posteriores se observan mal delimitados. No se observan focos de condensación. Discreto derrame pleural izquierdo. Corazón y grandes vasos sin cambios. Defecto de llene subsegmentario basal posterior derecho, sin signos de sobrecarga ventricular. No se observan otros trombos en la circulación pulmonar. Leve cantidad de líquido pericárdico. Hernia hiatal. Persisten las lesiones óseas con mayor componente esclerótico en este control.

Impresión:
Disminución de tamaño del nódulo pulmonar izquierdo y de las metástasis pulmonares. Signos del tromboembolismo pulmonar subsegmentario basal derecho. Metástasis óseas.